Descripción de hallazgos:
Adecuado contraste de la arteria pulmonar y sus ramas, no se observaron defectos de llenado que sugieran trombos. El tronco de la arteria pulmonar de calibre conservado, mide 29 mm. Corazón de tamaño normal. No se observa derrame pericárdico. Calcificaciones en arterias coronarias. Aorta torácica permeable y de calibre normal, presenta algunas placas de ateroma en la porción descendente. Linfonodos mediastínicos, axilares e hiliares bilaterales de hasta 13 mm en el grupo paraaórtico. Líquido pleural laminar derecho. Vía aérea principal permeable. No se identifica focos de condensación. Nódulos pulmonares calcificados bilaterales, benignos. Leve engrosamiento septal liso bilateral y del intersticio axial, asociado a tenue vidrio esmerilado perihiliar bilateral. Nódulo pulmonar sólido, ovalado, de 6 mm en el segmento basal lateral del lóbulo inferior derecho (167), que en examen de abdomen de marzo de 2020 medía 5 mm. Nódulo subpleural basal izquierdo con aspecto de linfonodo intrapulmonar. Imagen aérea de pared fina subpleural en el segmento medial del lóbulo medio, de 20 mm, inespecífica. Sin lesiones óseas de carácter agresivo. Aumento difuso de tamaño de la glándula tiroides.

Impresión:
Sin evidencias de tromboembolismo pulmonar. Signos de edema pulmonar. Ateromatosis coronaria. Bocio difuso.